Hallazgos: Tráquea y bronquios principales permeables. Elevación del hemidiafragma izquierdo, con desviación de las estructuras del mediastino a derecha. No se observan condensaciones ni nódulos pulmonares mayores de 4 mm. Pericardio y superficie pleural sin alteraciones. Grandes vasos mediastínicos de calibre y trayecto normales. Arteria subclavia derecha aberrante como variante. Corazón de tamaño normal. No se observan adenopatías mediastínicas. Esqueleto torácico sin lesiones de aspecto infiltrativo ni destructiva evidentes. Hernia hiatal por deslizamiento. Dos imágenes nodulares adyacentes al hilio esplénico, de hasta 8 mm, que podría corresponder a bazos accesorios o bien a linfonodos.
Impresión diagnóstica: Ascenso significativo del hemidiafragma izquierdo con desviación de estructuras mediastínicas a derecha que puede ser secundaria a parálisis o eventración. Hernia hiatal por deslizamiento.